TOMOGRAFÍA COMPUTADA DE TÓRAX
DESCRIPCIÓN DE HALLAZGOS: Examen técnicamente adecuado, con buena opacificación de la arteria pulmonar y sus ramas. No se observa defectos de llene en el árbol arterial pulmonar compatibles con trombos. Tronco de la arteria pulmonar de 24 mm de diámetro. Cámaras cardiacas de tamaño conservado, con relación VD/VI < 1. Grandes vasos mediastínicos sin alteraciones. No se identifica linfonodos mediastínicos aumentados de tamaño. Pericardio sin alteraciones. Derrame pleural izquierdo leve. Árbol traqueo-bronquial principal permeable. Foco de relleno alveolar asociado a bronquiestasias por tracción en el LSI ya visibles en estudio previo, probablemente secuelar. Opacidades en vidrio esmerilado bilaterales de predominio peribroncovascular asociado a engrosamiento septal liso. Nódulo en vidrio esmerilado de 9 mm en el LSD (imagen 54). Atelectasia parcial de ambos lóbulos inferiores en sus segmentos posteriores. Esqueleto torácico sin lesiones infiltrativas evidentes. Mastectomía izquierda.
IMPRESIÓN: Examen sin evidencias de tromboembolismo pulmonar. Signos de congestión pulmonar. Derrame pleural izquierdo leve. Atelectasias en los segmentos basales posteriores. Nódulo en vidrio esmerilado en el LSD, se sugiere correlacionar con antecedentes clínicos y controlar.